Tomografía computada de tórax

Hallazgos:
Se logra adecuado contraste a nivel de arteria pulmonar y ramas segmentarias. No se observan defectos de llene sugerentes de trombos. Tronco de la arteria pulmona mide 2,8 cm. Cámaras cardiacas de tamaño aumentado a expensas de cavidades izquierdas Árbol tráqueo-bronquial principal permeable. Grandes vasos mediastínicos de trayecto y calibre normal. Engrosamiento de septos interlobulillares asociado a áreas parecheadas en vidrio esmerilado bilaterales. No se observa derrame pleural. Adenopatías mediastínicas e hiliares, las mayores subcarinales de hasta 29 mm. Fractura por aplastamiento de D6 con adecuando alineamiento del muro posterior.

Impresión diagnóstica:
Los hallazgos descritos en parénquima pueden corresponder a congestión pulmonar. Correlacionar con antecedentes clínicos. Adenopatías mediastínicas e hiliares, inespecíficas. Fractura por aplastamiento de D6 /addendum 3/20/2013 Addendum escrito por: Addendum: